HALLAZGOS:
Tráquea y bronquios principales permeables. Pequeño engrosamiento focal traqueal anterior-derecho a nivel de la tiroides, de 4 mm, sin cambios respecto a estudio previo. Pulmones adecuadamente insuflados, sin imágenes de condensación. Opacidad nodular peribronquiolar de 3 mm en el segmento superior del lóbulo inferior izquierdo (imagen 170), sin cambios desde 2017. No han aparecido nuevos nódulos. Trazas de enfisema centrolobulillar y leve enfisema paraseptal estable. No se observa derrame pleural ni neumotórax. Corazón de tamaño normal. No se observa derrame pericárdico. Grandes vasos mediastínicos permeables y de calibre normal. Ateromatosis aórtica. Reservorio de quimioterapia en región pectoral derecha con extremo de catéter en aurícula derecha. No se observan linfonodos mediastínicos, hiliares ni axilares mayores a 10 mm. Esqueleto torácico sin lesiones de aspecto agresivo. Cambios degenerativos de la columna dorsal. Lesión de estipe adiposa en el espesor del músculo deltoides derecho, sin cambios en su porción visible. Pequeños nódulos tiroideos hipodensos derechos.

IMPRESIÓN:
Sin evidencia de diseminación torácica. Enfisema pulmonar leve. Ateromatosis aórtica. Pequeños nódulos tiroideos derechos.